Hallazgos: Tráquea y bronquios principales permeables. No se identifica focos de condensación pulmonar. Persisten sin variaciones los nódulos parcialmente calcificados del LSD (imagen 96) y del LM (imagen 208), uno de 2mm en LSI (imagen 140) y otro en segmento superior del LII en la cisura oblicua de 2 mm (imagen 115). No han aparecido nuevas imágenes nodulares. Pleura y pericardio sin alteraciones. Corazón de tamaño normal. Calcificaciones coronarias. Grandes vasos mediastínicos de calibre y trayecto normales. Placas de ateroma parcialmente calcificadas en tronco arterial braquicefálico, raíz de la subclavia izquierda, arco y aorta descendente. No se observa adenopatías mediastínicas. No se identifica lesiones óseas traumáticas ni destructivas.
Impresión diagnóstica: Examen sin cambios respecto a estudio previo.